Hallazgos:
Árbol tráqueo bronquial permeable. En el segmento anterior del lóbulo superior derecho se identifica un nódulo con atenuación en vidrio esmerilado de 4 mm. En el segmento apical del lobulo superior derecho se observa un nódulo de 2 mm que impresiona corresponder a impactación mucosa de la vía aérea pequeña. Calcificaciones parietales aórticas. Tronco de la arteria pulmonar presenta un diámetro dentro de límites normales altos. Corazón de adecuado tamaño. Linfonodos de hasta 9 mm. a nivel de la ventana aortopulmonar. En la cara anterior de la cuarta costilla derecha se identifica una imagen lítica expansiva, de 3,5 cm., no calcificada, que presenta corteza adelgazada. Su aspecto es compatible con lesión de estirpe condroide. Ha experimentado discreto aumento de tamaño con respecto a controles previos.

Impresión:
Pequeño nódulo pulmonar de aspecto indeterminado, estable en tamaño. Lesión costal derecha de aspecto condroide, con discreto crecimiento en relación a controles previos.